Tomografía computada de tórax
Descripción de hallazgos: Tráquea y bronquios principales permeables. Persisten bronquiectasias quísticas en el segmento apicoposterior del lóbulo superior izquierdo y algunas otras bronquiectasias varicosas en lóbulo medio, língula, así como en la periferia de los segmentos apical del lóbulo superior derecho y apicoposterior del lóbulo superior izquierdo. Ha aumentado el compromiso pulmonar difuso bilateral, con mayor engrosamiento septal, especialmente en la regiones medias del pulmón, bandas parenquimatosas retráctiles y focos de condensación peribroncovasculares bilaterales también retráctiles, varios de morfología nodular. El foco de condensación de mayor tamaño, actualmente se ubica en la periferia del segmento apical del lóbulo superior derecho. No se observa neumotórax ni derrame pleural. Leve aumento difuso de tamaño de la glándula tiroides. Dilatación del tronco arteria pulmonar hasta 33 mm. Corazón con aparente dilatación de las cámaras derechas. Leve derrame pericárdico. Linfonodos mediastínicos prevasculares, paratraqueales superiores e inferiores derechos, hiliares bilaterales, diafragmáticos anteriores derechos, del ligamento pulmonar a derecha y en cadenas mamarias internas aumentados de tamaño hasta 12 mm. Sin lesiones óseas de carácter agresivo. Bazo aumentado de tamaño.
Impresión: Progresión del compromiso pulmonar bilateral, según lo descrito. No es posible diferenciar si algunos de los focos de condensación son de origen inflamatorio o son parte del compromiso pulmonar de base. Bronquiectasias bilaterales, en general estables. Signos de hipertensión pulmonar. Adenopatías mediastínicas, hiliares y en cadenas mamarias internas. Leve derrame pericárdico. Bocio leve. Esplenomegalia.